HALLAZGOS:
Examen con adecuada opacificación del tronco de la arteria pulmonar de sus ramas, sin identificarse imágenes sugerentes de trombos. Grandes vasos mediastínicos de calibre normal, permeables. El tronco de la arteria pulmonar mide 26 mm. Ateromatosis aórtica y de vasos supraaórticos. Corazón de tamaño normal, con relación VD/VI menor a 1. No se observa derrame pericárdico. Adenopatía aortopulmonar de 11 mm. Adenopatías hiliares bilaterales. No se observa derrame pleural ni neumotórax. Vía aérea principal permeable. Focos de vidrio esmerilado periféricos bilaterales, algunos de morfología redondeada, que comprometen todos los lóbulos pulmonares, con discreto predominio en los lóbulos inferiores, asociado a bandas atelectásicas subsegmentarias bilaterales. No se identifican lesiones óseas de aspecto agresivo. Colecistolitiasis.

IMPRESIÓN:
Examen sin evidencia de tromboembolismo pulmonar. Neumonía multifocal, con patrón altamente sugerente de COVID-19. Adenopatías hiliares y mediastínica. Ateromatosis aórtica y de vasos supraaórticos. Colecistolitiasis.